Tomografía computada de tórax
Hallazgos: Adecuada opacificación de la arteria pulmonar y sus ramas principales. No se observan defectos de llene en el árbol arterial pulmonar compatibles con trombos. Tronco de la arteria pulmonar de 26 mm de diámetro. Cámaras cardíacas de tamaño conservado, con relación VD/VI < 1. Leve líquido pericárdico sin cambios. Calcificaciones en arterias coronarias. Grandes vasos mediastínicos permeables y de calibre conservado. Elongación y presencia de algunas placas calcificadas parietales aórticas y en troncos supraaórticos. Árbol traqueo-bronquial principal permeable. No se observa focos de condensación. Consolidación lobar inferior izquierda, de aspecto atelectásico. Asocia ausencia de representación del árbol bronquial respectivo, que impresiona ocupado por contenido mucoso. Atelectasia parcial del lóbulo superior izquierdo y otras subsegmentarias de los lóbulos superior e inferior derechos. Tubo de drenaje en cavidad pleural izquierda, con extremo distal en el aspecto posterolateral del tercio medio del campo pulmonar. Moderado derrame pleural izquierdo, de menor cuantía y con presencia de lóculos que han disminuido de tamaño. Escasas burbujas de gas, adyacentes al drenaje pleural. No observo engrosamientos nodulares de las hojas pleurales. Leve a moderado derrame pleural derecho, que ha aumentado significativamente, con densidad líquida y sin signos de organización. Persisten las adenopatías mediastínicas. Catéter venoso central subclavio derecho con extremo distal en la union cavoatrial. Resto del estudio sin nuevos hallazgos.
Impresión: Examen sin evidencia de tromboembolismo pulmonar. Moderado derrame pleural izquierdo loculado, de menor cuantía. Aumento del derrame pleural derecho, sin signos de loculación y de leve a moderada cuantía. Atelectasias bilaterales, con compromiso lobar inferior izquierdo, posiblemente con contenido mucoso endobronquial.